Informe de TC de tórax

Hallazgos:
Vía aérea principal permeable. Leve engrosamiento parietal bronquial en lóbulos superiores. No se observa focos de condensación ni nódulos de carácter sospechoso. Tenues densidades micronodulares centrolobulillares en vidrio esmerilado en lóbulos superiores, posiblemente bronquiolitis respiratoria en relación con hábito tabáquico. Superficies pleurales y pericardio sin alteraciones. Corazón de tamaño normal. Grandes vasos mediastínicos de trayecto calibre normales. No se observa linfonodos mediastínicos aumentados de tamaño. Esqueleto torácico sin lesiones destructivas evidentes. Pequeños nódulos hipodensos tiroideos bilaterales.

Impresión:
Examen sin hallazgos de significado patológico.